INFORME DE TC DE TÓRAX
HALLAZGOS: Vía aérea principal permeable. Al menos dos imágenes nodulares nodulares en el tercio distal de la tráquea, la mayor en el aspecto posterior, de 5 mm, que ya estaban presente en estudio previo. No se observa focos de condensación. Ha aparecido un nódulo sólido de 10 mm en el segmento apical del lóbulo superior derecho (imagen 58). No se observa derrame pleural. Grandes vasos mediastínicos permeables y de calibre conservado. Placas de ateroma calcificadas parietales aórticas. Corazón de tamaño conservado. No se observa derrame pericárdico. Calcificaciones coronarias. No se observa linfonodos mediastínicos o hiliares mayores de 10 mm. Muy pequeños nódulos hipodensos tiroideos bilaterales. No se observa lesiones óseas infiltrativas. Leve acuñamiento anterior de T12.
IMPRESIÓN: Aparición de nódulo pulmonar sólido en el lóbulo superior derecho. Pequeños nódulos traqueales, inespecíficos y sin cambios. Ateromatosis aortocoronaria.